TC de tórax

Hallazgos:
Tráquea y bronquios principales permeables. Impactación mucosa en el bronquio segmentario basal lateral del lóbulo inferior izquierdo. Engrosamiento difuso de las paredes bronquiales. Pulmones sin imágenes de condensación ni nódulos pulmonares sospechosos. Área focal de retículo y bronquiolectasias por tracción periférica en el segmento lateral del lóbulo medio. No se identifica derrame pleural. Corazón de tamaño normal. Mínima cantidad de líquido pericárdico. Grandes vasos mediastínicos de trayecto y calibre normales. Ateromatosis aórtica y abundantes placas calcificadas en arterias coronarias. No se observa linfonodos mediastínicos aumentados de tamaño. Pequeño foco esclerótico de aspecto no agresivo, de 5 mm en la séptima costilla izquierda. Pequeñas costillas cervicales bilaterales. Pequeña hernia hiatal por deslizamiento.

Impresión:
Examen sin evidencia de diseminación torácica. Ateromatosis aortocoronaria. Fibrosis focal en el lóbulo medio.